Informe de TC de tórax

Hallazgos:
Tráquea y bronquios principales permeables, de calibre normal. Enfisema paraseptal y centrolobulillar leves. Retículo y áreas de panal de abeja periféricas de predominio en segmentos superiores de ambos lóbulos inferiores. No se observan focos de condensación, derrame pleural ni neumotórax. No se observa linfonodos mediastínicos mayores de 10 mm. Corazón de tamaño normal. Sin derrame pericárdico. Stent en arteria coronaria ascendente anterior. Grandes vasos mediastínicos de trayecto y calibre normal. Ateromatosis mixta aórtica y de vasos supraaórticos Espondilosis dorsal. Suturas metálicas esternales continuas.

Impresión diagnóstica:
Enfermedad pulmonar intersticial difusa. Enfisema pulmonar.